TOMOGRAFÍA COMPUTADA DE TÓRAX
DESCRIPCIÓN DE HALLAZGOS: Traquea y bronquios principales de calibre conservado y permeables. Condensación del lóbulo inferior izquierdo asociado a focos de opacidad de relleno alveolar con broncograma aéreo en los segmentos posterior del lóbulo superior, el superior del lóbulo inferior y el basal posterior del lóbulo inferior derechos, sin evidencias de cavitación. Pequeños nódulos en vidrio esmerilado de hasta 10 mm en el segmento superior del lóbulo superior derecho Silueta cardiaca de tamaño normal. No se observa neumotorax No se observa derrame pleural significativo en este estudio sin contraste
IMPRESIÓN DIAGNÓSTICA: Condensacion lobar inferior izquierda asociada a focos de condensacion en el lobulo superior e inferior derechos. Pequeños nodulos en vidrio esmerilado en lobulo supérior derecho que impresionana de origen infeccioso.